Tomografía computada de tórax
Descripción de hallazgos: Árbol traqueo-bronquial principal permeable. Bandas atelectásicas basales bilaterales en el lóbulo inferior izquierdo y en la língula. Pequeños nódulos de 2 mm en el segmento anterior del lóbulo superior derecho (serie 1, imagen 166), subpleural de 3 mm en el segmento lateral del lóbulo medio (serie 1, imagen 229) y en el segmento anterior de lóbulo superior izquierdo (imagen 156) ya visualizados en examen previo. Los nódulos descritos no muestran cambios significativos. No han aparecido otros nódulos. No se observa imágenes de condensación. No se observa derrame pleural ni pericárdico. Corazón de tamaño normal. Falta de representación de las venas yugular interna, subclavia y braquiocefálica izquierdas, con desarrollo de circulación colateral en el hemitórax superior derecho. Restantes vasos mediastínicos de trayecto y calibre conservados. Linfonodos paraesofágico izquierdo de 10 mm, sin cambios respecto examen previo. Reservorio de quimioterapia sobre la superficie del músculo pectoral izquierdo, con extremo distal del catéter en vena braquiocefálica izquierda. Esqueleto torácico sin lesiones traumáticas ni destructivas.
Impresión: Pequeños nódulos pulmonares bilaterales, sin cambios respecto a examen previo. Adenopatía paraesofágica inferior izquierda, sin cambios. Signos de trombosis venosa crónica yugular, subclavia y braquiocefálica izquierdas.